TC DE TÓRAX
HALLAZGOS: Arbol tráqueo bronquial principal permeable. Aorta y arterias pulmonares de trayecto y calibre normales. Adenopatías mediastínicas paratraqueales y subcarinales con calcificaciones en su espesor. También se observan adenopatías hiliares bilaterales calcificadas. Bandas atelectásicas o cicatriciales en el lóbulo superior derecho. Opacidad focal en vidrio esmerilado en el lóbulo superior izquierdo, no presente en exámenes previos. Cámaras cardíacas de tamaño normal. No se observa derrame pleural.
IMPRESIÓN: Adenopatías hiliares y mediastínicas calcificadas bilaterales. Opacidad focal de atenuación en vidrio esmerilado en el lóbulo superior izquierdo cuya naturaleza no es posible precisar. Se sugiere controlar.